Informe de TC de tórax

Hallazgos:
Vía aérea central permeable. No se identifican imágenes de condensación. Retículo periférico de predominio en ambas bases pulmonares algo mayor a izquierda, asociado a algunas bronquiolectasias por tracción en ambos lóbulos inferiores. Nódulo subsólido de 4 mm en segmento superior del lóbulo inferior derecho (imagen 161). Enfisema centroacinar leve en segmento apical del lóbulo superior derecho. No se identifica derrame pleural ni neumotórax. Corazón de tamaño normal, sin derrame pericárdico. Grandes vasos mediastínicos de trayecto y calibre normales. Ateromatosis parcialmente calcificada de la aorta, vasos supraaórticos y arterias coronarias. No se identifican adenopatías mediastínicas. Hernia diafragmática izquierda con ascenso del estómago, mesocolon densa de colon transverso, determinada desplazamiento anterior del corazón y disminución de volumen del lóbulo inferior izquierdo. Imagen quística de 24 mm en mesocolon transverso ascendido, posiblemente un linfangioma. Cambios degenerativos de la columna dorsolumbar con aumento de la cifosis. No identifico lesiones óseas de aspecto agresivo.

Impresión:
Enfermedad pulmonar intersticial difusa con algunos elementos de fibrosis. Leve enfisema pulmonar paraseptal. Nódulo subsólido en lóbulo inferior derecho, indeterminado. Ateromatosis parcialmente calcificada aórtica, de vasos supraaórticos y coronaria. Hernia diafragmática izquierda sin signos de complicación actual.